Informe de TC de tórax
Descripción de hallazgos: Tráquea y bronquios principales permeables. Pulmones bien insuflados, sin focos de condensación. Grandes vasos mediastínicos de trayecto y calibre normales, con algunas placas de ateroma calcificadas en la aorta. No se identifica linfonodos mediastínicos aumentados de tamaño. Corazón de tamaño normal. Fractura antigua de 6to y 7mo arcos costales derechos.
Impresión: Ateromatosis cálcica aórtica. Fractura antigua de 6to y 7mo arcos costales derechos.